Tomografía computada de tórax
Hallazgos: Aneurisma de aorta torácica descendente con un calibre máximo de hasta 54 mm, trombosado. Extensa ateromatosis que compromete desde el cayado aórtico, con algunas placas de aspecto vulnerable. El resto de la aorta torácica es de calibre y trayecto conservados. Medidas de la aorta: Segmento Medida (mm) Anillo valvular aórtico 27 Porción sinusal 31 Unión sino-tubular 25 Aorta ascendente 33 Arco aórtico 29 Aorta descendente 54 Tronco de la arteria pulmonar de 29 mm de diámetro. Corazón de tamaño en el límite superior de lo normal. Linfonodos mediastínicos de tamaño normal. Superficies pleurales y pericardio sin alteraciones. Árbol traqueo-bronquial principal permeable. Pulmones adecuadamente insuflados, sin imágenes de condensación ni nódulos. Moderado enfisema paraseptal y centroacinar, bilateral, más evidente en ambos lóbulos superiores. Leve derrame pleural derecho. Esqueleto torácico sin lesiones.
Impresión: Aneurisma de aorta torácica, trombosado. Ateromatosis aórtica, con algunas placas de aspecto vulnerable. Moderado enfisema de predominio centroacinar. Leve derrame pleural derecho.